Tomografía computada de tórax
Hallazgos: Tráquea y bronquiofuentes principales permeables. Tronco de arteria pulmonar y ramas principales levemente aumentadas de calibre. Leve dilatación de aorta descendente con diámetro de 36 mm. Enfisema centrolobulillar y paraseptal. Cambios post quirúrgicos de lobectomía superior derecha. En la periferia del lóbulo inferior derecho se observa una masa infiltrativa que mide 7.3 x 3.2 cm en el eje axial, con invasión de las partes blandas y de los arcos posteriores de la 6 y 7 costillas. Nódulo especulado de 18 mm en el segmento apicoposterior del LSI con una pequeña cavitación. Nódulos pulmonares tipo sólidos de 6 - 8 mm en segmento anterior del lóbulo inferior derecho y segmento superior del lóbulo inferior izquierdo. Nódulo en vidrio esmerilado de 7 mm en segmento ápico posterior del lóbulo superior izquierdo. Además existe una lesión de 12 mm hiperdensa en el cuerpo vertebral de la novena vértebra dorsal. Linfonodos mediastínicos e hiliares izquierdos aumentados de tamaño. Corazón de tamaño conservado. Pericardio sin alteraciones. No se observa derrame pleural. Calcificaciones parietales a nivel del arco aórtico y aorta descendente. Adenopatías axilares, supraclaviculares y cervicales inferiores izquierdas. Nódulos tiroideos bilaterales.
Impresión: Masa pulmonar derecha de aspecto neoplásico con invasión amplia de la pared torácica. Nódulo pulmonar en el LSI de aspecto neoplásico. Nódulos pulmonares bilaterales de naturaleza indeterminada. Adenopatías hiliares izquierdas, mediastínicas, supraclaviculares y axilares izquierdas. Enfisema centrolobulillar y paredseptal. Ateromatosis cálcica de la aorta. Signos sugerentes de hipertensión pulmonar.